Informe de TC de tórax
Hallazgos: No se observa enfisema. Pulmones de volumen conservado. Imágenes aisladas de bronquiectasias cilíndricas en el lóbulo superior derecho y língula. No se observa focos de condensación. No se observa el derrame pleural. Estructuras vasculares mediastínicas sin alteraciones, salvo placas calcificadas aisladas en las paredes aórticas. También se observan algunas calcificaciones en la arteria pulmonar izquierda. Cámaras cardiacas de tamaño normal.